TC de tórax

Descripción de hallazgos:
Tráquea y bronquios permeables. Escasas imágenes de enfisema. No se observan focos de condensación. No se observan nódulos sospechosos. No se observa derrame pleural. Grandes vasos del mediastino de trayecto y calibre conservado. Corazón de tamaño normal. Pericardio sin alteraciones. Linfonodos hiliares y mediastínicos de tamaño normal. No se observan adenopatías supraclaviculares o axilares. No se observan lesiones óseas destructivas.

Impresión:
Examen sin hallazgos sugerentes de diseminación secundaria intratorácica.